Tomografía computada de tórax
Descripción de hallazgos: Árbol traqueo bronquial principal permeable. Engrosamiento bronquial bilateral. En el segmento anterior del lóbulo superior derecho, se observa un pequeño nódulo de 2 mm, calcificado (imagen 43, serie 1), otro nódulo en segmento posterior del lóbulo superior derecho, sólido, de 4 mm, adyacente a la pleura mediastínica (imagen 104, serie 1), y un tercer nódulo en el segmento basal lateral del lóbulo inferior derecho, menor a 2 mm (imagen 198). En el pulmón izquierdo, segmento lingular medial, se observa un pequeño nodulo de 2 mm (imagen 161). No se observan focos de condensación. Enfisema paraseptal y centrolobulillar de predominio en lóbulos superiores. Leves cambios cicatriciales en el segmento basal posterior del lóbulo superior derecho. Superficie pleural y pericardio sin alteraciones. Corazón de tamaño normal. Grandes vasos mediastínicos de trayecto y calibre conservados, con calcificaciones parietales en la aorta. No se observan linfonodos mediastínicos aumentados de tamaño. Esqueleto torácico sin lesiones traumaticas ni infiltrativas evidentes. Espondilosis dorsal. Nódulo suprarrenal izquierdo con densidad en rango adiposo de 23 mm, compatible con un adenoma. Hernias diafragmáticas posteriores con contenido adiposo.
Impresión: Enfisema pulmonar. Pequeños nódulos pulmonares bilaterales, de naturaleza indeterminada.